Tomografía computada de tórax
Hallazgos: Ascenso de la cúpula frénica derecha. Árbol traqueo-bronquial principal permeable. No se identifica imágenes de condensación. Nódulo calcificado de 5 mm (imagen 170) en el segmento lateral del lóbulo medio, benigno. Nódulo sólido 6 mm en el segmento anterior del lóbulo superior derecho (152). Superficies pleurales y pericardio sin alteraciones. Corazón de tamaño conservado. Calcificaciones coronarias. Grandes vasos mediastínicos de calibre y trayecto conservado. Ateromatosis del arco aórtico y de la aorta descendente. No se observa linfonodos mediastínicos aumentados de tamaño. Esqueleto torácico sin lesiones han aparecido. Espondilosis dorsal.
Impresión: Pequeño nódulo del lóbulo superior derecho, de naturaleza indeterminada. Ateromatosis aórtica y coronaria.